TC de tórax
Hallazgos: Tráquea y bronquios principales permeables. En ambos campos pulmonares son visibles múltiples nódulos mal delimitados, los de mayor tamaño corresponden a nódulos de 9 mm. en el plano de la cisura mayor derecha, y el nódulo de 7 mm. en el segmento lingular inferior. No observo signos de compromiso intersticial. En el mediastino no se demuestra adenopatías. Pequeña hernia diafragmática postero-lateral izquierda no complicada. No hay derrame pleural ni pericárdico, superficies pleurales normales. Estructura ósea sin alteraciones.
Impresión: Múltiples nódulos pulmonares que en el contexto de la paciente plantean como primera posibilidad implantes, si bien dada su morfología (nódulos mal delimitados) también debiera plantearse la posibilidad de fueran inflamatorios, se sugiere controlar con tomografía computada en seis semanas.